Descripción de hallazgos: Árbol tráqueo-bronquial principal permeable. Grandes vasos mediastínicos de trayecto y calibre normal. Densidades centrolobulillares, algunas con atenuación en vidrio esmerilado y otras con configuración de árbol en brote en los segmentos superior y basal posterior del lóbulo inferior izquierdo, asociadas a aumento de grosor de las paredes bronquiales. Enfisema paraseptal en el segmento superior del lóbulo inferior izquierdo. No se observa nódulos pulmonares. No se observa derrame pleural. No se observa linfonodos mediastínicos aumentados de tamaño. Corazón de tamaño normal.
Impresión: Los hallazgos descritos a nivel del lóbulo inferior izquierdo son compatibles con bronquiolitis infecciosa. Se sugiere descartar etiología tuberculosa.